TC de tórax
Hallazgos: Árbol tráqueo-bronquial principal permeable. Grandes vasos mediastínicos de trayecto y calibre normal. Pulmones bien insuflados, sin sombras de condensación. Nódulo de 3 mm en el lóbulo superior derecho y pequeño nódulo de 2 mm en el lóbulo superior izquierdo. Se identifican 2 granulomas calcificados en el lóbulo inferior derecho. No se observa derrame pleural. Se observan linfonodos mediastínicos menores a 10 mm. Ateromatosis calcica de la aorta Corazón de tamaño normal. Prótesis valvular mitral Esofago levemente dilatado. Hernia hiatal. Suturas metálicas esternales, la superior fracturada pero no desplazada.
Impresión: Pequeños nódulos pulmonares bilaterales de naturaleza indeterminada. Hernia hiatal. Ateromatosis calcica de la aorta.